TC de tórax

Hallazgos:
Árbol tráqueo bronquial principal permeable con algunas secreciones e imágenes endoluminales en la pared de la tráquea con algunas calcificaciones en su interior, sin cambios respecto a estudio previo. Bronquiectasias del segmento apical del LSD sin cambios respecto a examen previo. Nódulos pulmonares bilaterales sólidos, el mayor de ellos de 10 mm en su diámetro mayor, que no han aumentado de número ni tamaño respecto a control anterior (imágenes 26, 27, 29, 36, 81, 95, 109). Quiste enfisematoso de 5 mm de diametro en el LSD, sin cambios. Opacidades reticulares pulmonares bilaterales periféricas de predominio en la base izquierda, sin cambios respecto a examen previo. No se observa panalización. No se observa derrame pleural ni pericárdico. Discreta irregularidad de la superficie pleural, mayor a derecha, sin cambios. Corazón de tamaño normal. Grandes vasos mediastínicos de trayecto y calibre normal. Escasas calcificaciones parietales aórticas y coronarias. Linfonodos cervicales inferiores derechos, mediastínicos e hiliares de hasta 11 mm, sin cambios respecto a examen previo. Esqueleto torácico sin lesiones traumáticas ni infiltrativas evidentes. Catéter de quimioterapia con extremo distal en la vena innominada.

Impresión:
Examen sin cambios significativos.